TOMOGRAFÍA COMPUTADA DE TÓRAX
HALLAZGOS: Tráquea y bronquios principales permeables, de calibre normal. Opacidades en vidrio esmerilado bilaterales de distribución predominante periférica y algunas peribroncovasculares que comprometen todos los lóbulos pulmonares. Además se observan focos de condensación con disminución de volumen hacia el aspecto posterior y basal de ambos lóbulos inferiores. Leve enfisema paraseptal y trazas de centroacinar. Algunos nódulos calcificados menores a 4mm, de aspecto benigno. No se aprecia derrame pleural ni pericárdico. Corazón de tamaño normal. Ateromatosis cálcica aórtica y de vasos supraaórticos. Calcificaciones en el plano valvular mitral. Calcificaciones coronarias escasas. Grandes vasos mediastínicos de calibre y trayecto conservados. Tronco de la arteria pulmonar de 26 mm. Linfonodos mediastínicos menores de 10 mm. Esqueleto torácico sin lesiones infiltrativas evidentes. Cambios degenerativos en columna. Calcificación puntiforme hepática con aspecto de granuloma.
IMPRESIÓN DIAGNÓSTICA: Hallazgos descritos altamente sugerentes de Neumonía Covid 19. Ateromatosis aortocoronaria. Leve enfisema pulmonar.